TC de tórax

Hallazgos:
Árbol traqueo-bronquial principal permeable. Pulmones sin imágenes de condensación ni nódulos. Discretas opacidades subpleurales dorsales bilaterales por hipoinsuflación. Se identifica en relación a la cisura mayor izquierda, en su aspecto anteroinferior, una bula de 58 x 72 x 76mm en sus diámetros transverso, anteroposterior y longitudinal respectivamente, con atelectasia subsegmentaria en relación a la língula, que no se modifica al adquirir la posición de prono. Resto de superficies pleurales y pericardio sin alteraciones. Corazón de tamaño normal. Calcificaciones en la válvula aórtica. Grandes vasos mediastínicos de trayecto y calibre normales. No se observan linfonodos mediastínicos aumentados de tamaño. Fractura costal mínimamente desplazada en el séptimo arco costal izquierdo. Cambios degenerativos de la columna dorsal. Aumento de volumen tiroideo.

Impresión diagnóstica:
Bula basal izquierda, que puede estar en contexto post-traumático. Fractura costal del séptimo arco costal izquierdo. Bocio. Se sugiere estudiar con ecografía.